Tomografía computada de tórax
Hallazgos: Árbol tráqueo bronquial principal permeable. Engrosamiento difuso de las paredes bronquiales. Opacidades parenquimatosas pulmonares ramificadas en lóbulo medio, língula y segmentos basales de lóbulos inferiores predominando a derecha, asociado a algunas opacidades en “vidrio esmerilado”, no observo foco de condensación ni lesiones cavitadas. Arteria pulmonar de calibre normal. En el mediastino se observa linfonodos levemente aumentados de tamaño en ubicación para traqueal inferior izquierda y subcarinales alcanzando hasta 8 mm de diámetro menor. Aorta y arteria pulmonar de calibre normal. Corazón de tamaño normal. No observo alteraciones pericárdicas ni derrame pleural.
Impresión diagnóstica: El patrón del compromiso pulmonar descrito es sugerente de una etiología infecciosa tipo bronquiolitis.